Tomografía computada de tórax
Descripción de hallazgos: Traquea y bronquios permeables, de calibre conservado. Parénquima pulmonar de estructura normal, sin focos de condensación ni nódulos sospechosos. Opacidades de aspecto atelectásico en la base del hemitórax izquierdo. Cambios quirúrgicos en la región tiroidea. Enfisema de las partes blandas en la región cervical y superior en el mediastino. En la región prevascular y paraaórtica se observan varias adenopatías adyacentes que miden entre 2 y 3 cm de diámetro. Grandes vasos de trayecto y calibre conservado. Corazón de tamaño normal. Pericardio sin alteraciones. Linfonodos hiliares normales. Catéter de drenaje en al región quirúrgica.
Impresión diagnóstica: Adenopatías mediastínicas prevasculares y para-aórticas. Cambios postquirúrgicos en el mediastino superior y cervical.